Tomografía computada de tórax
Descripción de hallazgos: Árbol tráqueo-bronquial principal permeable. Atelectasia cicatricial del lóbulo superior derecho con retracción del mediastino ipsilateral y sustitución del parénquima por numerosas bronquiectasias quísticas y varicosas. Además se observan otras bronquiectasias cilíndricas y varicosas bilaterales, de predominio en lóbulos inferiores. En general las bronquiectasias descritas mantienen similar extensión aunque muestran mayor engrosamiento parietal bronquial y leve aumento del contenido mucoso endoluminal, algunos calcificados. Opacidad pleuroapical izquierda de aspecto cicatricial. Mosaico de perfusión de predominio a izquierda. No se observa derrame pleural ni pericárdico. Corazón de tamaño normal. Grandes vasos mediastínicos de calibre conservados. Tronco de la arteria pulmonar de 28 mm de diámetro. No se observa linfonodos mediastínicos mayores de 10 mm Esqueleto torácico sin lesiones óseas traumáticas ni infiltrativas evidentes.
Impresión: Bronquiectasias bilaterales que mantienen similar extensión. El aumento del engrosamiento bronquial y del contenido mucoso respecto a examen previo, son signos que pueden traducir un mayor compromiso inflamatorio. Signos de bronquiolitis constrictiva. Atelectasia cicatricial del LSD.